Tomografía computada de tórax
Hallazgos: Árbol tráqueo-bronquial principal permeable. Grandes vasos mediastínicos de trayecto y calibre normal. Atelectasias subsegmentarias bibasales, asociadas a condensación mayor a izquierda. En segmento lingular superior, superior del inferior izquierdo, y apicoposterior de lóbulo superior izquierdo, existen algunos nódulos centrolobulillares en vidrio esmerilado sugerente de proceso infeccioso. Adenopatías paratraqueales de 11 y 13 mm, y axilar izquierda de 14 mm. No se observa derrame pleural. Corazón de tamaño normal. Esqueleto torácico sin alteraciones.
Impresión diagnóstica: Los hallazgos descritos son compatibles con proceso infeccioso del parénquima pulmonar. Adenopatías mediastínicas y axilar izquierda.